INFORME DE TC DE TÓRAX

DESCRIPCIÓN DE HALLAZGOS:
Vía aérea principal permeable con algunas imágenes compatibles con secreciones en el lumen de tráquea y bronquios principales. Acentuado engrosamiento de las paredes bronquiales en lóbulos inferiores. En la periferia del lóbulo superior derecho se observa algunos focos de vidrio esmerilado y otras áreas similares más pequeñas en el lóbulo inferior derecho y superior izquierdo. Hidroneumotórax leve a izquierda. Tubo pleural en el aspecto posterior del tercio superior de ese hemitórax. Derrame pleural laminar a derecha. Pequeño foco de condensación basal izquierdo. Pequeños nódulos menores de 4 mm. en la periferia del lóbulo inferior izquierdo. Grandes vasos mediastínicos de trayecto y calibre conservados, con algunas placas de ateroma parietales aórticas. Corazón de tamaño normal, con calcificaciones en arterias coronarias. Linfonodos mediastínicos de tamaño y morfología habituales. Fractura del octavo arco costal posterior izquierdo poco desplazada. Enfisema subcutáneo de la pared torácica izquierda.

IMPRESIÓN:
Leve Hidroneumotórax izquierdo. Alteración difusa de la vía aérea de patrón obliterativo. Derrame pleural laminar a derecha. Opacidades en vidrio esmerilado pulmonares bilaterales, de predominio en el lóbulo superior derecho, que pueden ser de origen hemorrágico o inflamatorio. Pequeño foco de condensación basal izquierdo. Ateromatosis cálcica aórtica y de arterias coronarias. Fractura del octavo arco costal izquierdo .